INFORME DE TC DE TÓRAX
DESCRIPCIÓN DE HALLAZGOS: Adecuada representación de la arteria pulmonar hasta sus ramas secundarias. No se observan imágenes endoluminales compatibles con trombo. Arteria pulmonar de calibre conservado, mide 22 mm a nivel del tronco. Cavidades cardiacas de tamaño conservado. Campos pulmonares adecuadamente insuflados. Se observan focos de condensación de aspecto nodular y con tendencia a la cavitación central, bilaterales el de mayor de ellas en el segmento apical del lóbulo inferior derecho ya presentes en el examen previo. No se observa derrame pleural Aorta torácica de calibre conservado. No se observan adenopatías hiliares ni mediastínicas.
IMPRESIÓN: Examen negativo para TEP. Nódulos pulmonares bilaterales con tendencia a la cavitación ya presentes en examen previo.